TC DE TÓRAX
DESCRIPCIÓN DE HALLAZGOS: Árbol traqueo-bronquial principal permeable. No se observan focos de condensación. Nódulo sólido de 4 mm en segmento medial del lóbulo medio (imagen 8), con aspecto de linfonodo intrapulmonar. No se identifican nódulos sospechosos. No se observa derrame pleural. Corazón de tamaño conservado. Válvula aórtica protésica con calcificaciones gruesas en el anillo. Calcificaciones en coronaria derecha, tronco izquierdo, descendente anterior y circunfleja. Electrodos epicárdicos. El corazón se encuentra en estrecho contacto (2 mm) con el aspecto posterior del esternón medido a nivel de la apófisis xifoides. La aorta ascendente está a 32 mm de la tabla interna del esternón. Placas de ateroma calcificadas marginales en la aorta ascendente proximal, cayado, descendente y origen de la carótida común izquierda, la cual se observa elongada. El tronco de la arteria pulmonar mide 26 mm de diámetro. No se observa linfonodos mediastínicos aumentado de tamaño. Alambres de esternotomía continuos. Pequeño granuloma hepático en lóbulo caudado. Hernia en línea media supraumbilical con anillo herniario de 25 mm y saco con tejido adiposo properitoneal de 26 mm de diámetro mayor, no complicada. Calcificación de 5 mm en el seno renal izquierdo.
IMPRESIÓN DIAGNÓSTICA: Válvula aórtica protésica con gruesas calcificaciones. Ateromatosis cálcica aórtica, en carótida izquierda y en arterias coronarias.